DESCRIPCIÓN DE HALLAZGOS: Tráquea y bronquios principales permeables. Los dos pequeños nódulos ubicados a nivel de una bifurcación bronquial en el lóbulo medio y otro en el lóbulo inferior izquierdo no han variado. En el lóbulo inferior derecho se observa una opacidad nodular de 5 mm, subpleural, sin cambios. Nódulo de 3 mm en el segmento basal posterior del lobulo inferior izquierdo y otro de 5 mm en el segmento apicoposterior del lobulo superior izquierdo, sin cambios. Nódulo de 4 mm en el segmento superior del lobulo inferior derecho, sin cambios. Opacidad en vidrio esmerilado de 1 cm de diámetro en el segmento basal lateral del lobulo inferior izquierdo, sin cambios. Dos bulas aisladas en el pulmón derecho, la mayor de ellas de 1.4 cm. No se observan focos de condensación ni signos de compromiso intersticial. Ateromatosis aórtica. No se observan linfonodos hiliares o mediastínicos aumentados de tamaño. Corazón de tamaño normal. Hernia hiatal por deslizamiento. No se observan lesiones óseas. Cambios posquirúrgicos de pared torácica Nódulo tiroídeo derecho de 2.1 cm de diámetro. Se observa una adenopatía en el ligamento gastrohepático de 15 mm.
IMPRESIÓN: Ca de mama derecha operado Pequeños nódulos pulmonares, sin cambios con respecto a control previo. Nódulo tiroídeo derecho. Hernia hiatal por deslizamiento. Aumento de tamaño de adenopatía del ligamento gastrohepatico.